Hallazgos:
Tubo endotraqueal bien situado. Sonda enteral avanzada hasta abdomen (su extremo distal no es visible). Dehiscencia de la esternotomía media. Suturas metálicas de esternotomía sin signos de fractura. Vía venosa central, cuyo extremo distal se sitúa en vena cava superior. Grandes vasos mediastínicos de trayecto y calibre normales. Condensación lobar inferior bilateral y condensación parcial del resto de los lóbulos pulmonares asociadas a brocograma aéreo. Derrame pleural izquierdo leve. Por su distribución no gravitatorio dependiente impresiona estar encapsulado. Derrame pleural derecho leve. No se observa linfonodos mediastínicos aumentados de tamaño. Corazón de tamaño normal.

Impresión:
Imágenes compatibles con neumonia lobar multifocal, asociado a derrame pleural. Dehiscencia de la esternotomía-